Informe de TC de tórax

Descripción de hallazgos:
Derrame pleural encapsulado a derecha en el aspecto póstero lateral y póstero medial. También se observa un lóculo pleural en el plano de la cisura mayor a derecha. Ascenso gástrico retro esternal. Sonda en el estómago ascendido. Imagen sugerente de coleccion mediastinica adyacente al estomago ascendido de aproximadamente 6 cm de diametro Calcificaciones parietales aórticas. Linfonodos hiliares izquierdos calcificados. Nódulo pulmonar izquierdo calcificado. Cámaras cardiacas discretamente aumentada de tamaño. Calcificaciones parietales aórticas. Línea venosa en vena cava superior. Trayecto fistuloso en la base del cuello con medio de contraste en su interior. Se origina en la anastomosis gastroesofágica y se exterioriza a piel.